TC de tórax
Descripción de hallazgos: Árbol traqueo-bronquial principal permeable. Secreciones en tráquea, bronquio fuente izquierdo y bronquios segmentarios del lóbulo inferior izquierdo. Engrosamiento bronquial difuso. Numerosos focos de condensación bilaterales, opacidades de relleno alveolar y nódulos centrolobulillares en todos los lóbulos pulmonares, con un extenso foco de condensación que compromete prácticamente la totalidad del lóbulo inferior izquierdo y otros focos de menor tamaño en el segmento apicoposterior del lóbulo superior izquierdo, en lóbulo medio y en el segmento superior del lóbulo inferior derecho. Leve derrame pleural izquierdo, sin signos de loculación. Leve derrame pericárdico. Grandes vasos mediastínicos de calibre conservado. Aorta elongada, con placas parietales calcificadas. Corazón de tamaño normal. Escasas calcificaciones en el plano de la válvula aórtica. Adenopatías paratraqueales derechas, hiliares bilaterales y subcarinales de hasta 15 mm, posiblemente reactivas. Esqueleto torácico sin lesiones de aspecto destructivo evidentes.
Impresión: Focos de condensación multifocales, con extenso foco de condensación del lóbulo inferior izquierdo. Leve derrame pleural izquierdo sin signos de loculación. Leve derrame pericárdico. Ateromatosis aórtica.